Tomografía computada de tórax
Hallazgos: Numerosos nódulos pulmonares sólidos bilaterales: Tres nódulos de 3 a 5 mm en el lóbulo medio (imagen 140,145, 168). Cuatro nódulos de 2 a 6 mm en el LII, algunos cavitados (segmento basal posterior , imagen 188; segmento basal antero medial, imagen 154; segmento superior, imagen 102, 104). Tres nódulos de 3 a 5 mm en el LID ( segmento superior, imagen 112; segmento basal lateral ,imagen 163; segmento basal medial (imagen 225). Cambios postquirúrgicos en el lóbulo inferior derecho. Via aérea principal permeable. Como variante anatómica se observa un bronquio traqueal para el segmento apical del lóbulo superior derecho No se observa linfonodos mediastinicos aumentados de tamaño. Corazón de tamaño normal. No se observa derrame pleural. Catéter de quimioterapia con su extremo distal en vena cava superior.
Impresión: Nódulos pulmonares bilaterales compatibles con metástasis. Cambios post quirúrgicos en el lóbulo inferior derecho.